Informe de TC de tórax

Hallazgos:
Tráquea permeable y de calibre normal. Bronquiectasias cilíndricas en el lóbulo medio y língula. Grandes vasos mediastínicos de trayecto y calibre normal. Pulmones bien insuflados, sin sombras de condensación. No se observan signos de atrapamiento aéreo. Nódulo pulmonar de 4 mm en el segmento superior del lóbulo inferior derecho. Nódulo pulmonar con atenuación en vidrio esmerilado de 4 mm en el segmento superior del lóbulo inferior izquierdo. No se observa derrame pleural. No se observa linfonodos mediastínicos aumentados de tamaño. Corazón de tamaño normal. Se observan dos lesiones focales hepáticas hipodensas del lóbulo izquierdo de hasta 6 mm de aspecto quístico.

Impresión:
Bronquiectasias cilíndricas del lóbulo medio y língula. Nódulos pulmonares bilaterales de naturaleza indeterminada.